Hallazgos: Vía aérea principal permeable. No se observan focos de condensación. Pequeños nódulos pulmonares bilaterales de menos de 5 mm, sin variaciones de tamaño. Fenómenos de impactación mucosa en la vía aérea pequeña en el lóbulo superior derecho, algunos calcificados, sin variaciones. No se observa derrame pleural. Grandes vasos mediastínicos de calibre conservado, con placas de ateroma parietales calcificadas aórticas y en troncos supraaórticos. Corazón levemente aumentado de tamaño, con extensas calcificaciones en arterias coronarias. Linfonodos retrocrurales y paraaórticos derechos levemente aumentados de tamaño hasta 10 mm, sin cambios. Catéter reservorio de quimioterapia con extremo en vena cava superior. Dispositivo marcapaso en pared torácica anterior izquierda con electrodos en aurícula y ventrículo derechos.
Impresión: Pequeños nódulos pulmonares bilaterales, de naturaleza indeterminada, estables en tamaño. Ateromatosis cálcica aórtica, de troncos supraaórticos y de arterias coronarias cardiomegalia leve. Linfonodos paraaórticos y retrocrurales derechos levemente aumentados de tamaño, sin cambios.